Hallazgos:
Vía aérea principal permeable, secreciones en tráquea y bronquios principales. Engrosamiento difuso de las paredes bronquiales. No se observa focos de condensación ni nódulos pulmonares de aspecto sospechoso. Leve enfisema pulmonar paraseptal. Densidades micronodulares centrolobulillares en vidrio esmerilado en los lóbulos superiores. No se identifica derrame pleural. Vasos mediastínicos de calibre normal. Corazón de tamaño normal, sin derrame pericárdico. Pequeñas calcificaciones en arterias coronarias. No se observaron adenopatías. Tampoco lesiones óseas de carácter agresivo.

Impresión:
Leve enfisema pulmonar y micronódulos en lóbulos superiores que sugieren bronquiolitis respiratoria en relación con hábito tabáquico. Ateromatosis coronaria.